HALLAZGOS: Árbol traqueo-bronquial principal permeable. Pulmones adecuadamente insuflados, sin imágenes de condensación ni nódulos. Superficies pleurales y pericardio sin alteraciones. No se observa neumotórax ni derrame pleural. Corazón de tamaño normal. Grandes vasos mediastínicos de trayecto y calibre normales. Se identifica un nódulo en el tejido adiposo mediastínico anterior, por delante del arco aórtico, mide 9 mm en su diámetro menor y escaso tejido tímico en mediastino anterior. Linfonodo paracardíaco derecho de 6 mm, inespecífico. Esqueleto torácico sin lesiones traumáticas ni infiltrativas evidentes. Cálculo en la vesícula de 20 mm en el bacinete. Calcificación en el seno renal izquierdo de 1 mm.
IMPRESIÓN: Nódulo mediastínico anterior, que pudiera corresponder a linfonodo o tejido tímico. Colelitiasis Microlitiasis renal izquierda.